Informe de TC de tórax

Descripción de hallazgos:
Árbol traqueo-bronquial principal permeable. Pequeño nódulo de 3 mm (Imagen 196) en segmento basal lateral del LII. Granuloma calcificado de 3 mm en segmento basal posterior del LID (Imagen 134). Opacidades con atenuación en vidrio esmerilado, parcheadas, de distribución peribroncovascular y periféricas en lóbulo superior derecho y otros aislados, subpleurales en lóbulo medio, segmento basal posterior derecho y basal lateral izquierdo. Atelectasias subsegmentarias bibasales. Superficies pleurales lisas. No se observa derrame pleural. Corazón de tamaño normal. Leve cantidad de líquido pericárdico. Grandes vasos mediastínicos de trayecto y calibre normales. Ateromatosis aórtica y coronaria. No se observan linfonodos mediastínicos aumentados de tamaño. Pequeña hernia hiatal por deslizamiento. Esqueleto torácico sin lesiones traumáticas ni destructivas, con cambios degenerativos multisegmentarios.

Impresión:
Los hallazgos descritos pueden estar en contexto de proceso inflamatorio-infeccioso en evolución. Pequeño nódulo pulmonar, de carácter inespecífico. Ateromatosis aortocoronaria.